Informe de TC de tórax
Hallazgos: Árbol tráqueo-bronquial principal permeable. Pulmones bien insuflados, no se observan imágenes de condensación. Numerosos nódulos pulmonares sólidos bilaterales distribuidos difusamente, el mayor de 10 mm en el segmento basal anteromedial del LII. No se observa derrame pleural. Adenopatía mediastínica prevascular de 12 mm. Grandes vasos mediastínicos de trayecto y calibre normal. Corazón de tamaño normal. A nivel de la tiroides se observa una masa heterogenea de 44 x 53 x mm en los diámetros antero-posterior y transverso respectivamente, que se extiende hacia el mediastino anterior en estrecho contacto con la cara antero lateral izquierda de la traquea con leve desplazamiento de ésta a la derecha.
Impresión: Masa tiroidea con extensión hacia mediastino anterior concordante con diagnostico de referencia. Numerosos nódulos pulmonares bilaterales compatibles con implantes secundarios.